TC de tórax

Hallazgos:
Se logra adecuado adecuada opacificación de arteria pulmonar y sus ramas segmentarias. No se observan defectos de llene liminales sugerentes de trombos. Arteria pulmonar de calibre normal (22 mm) a nivel de la bifurcación. Cámaras cardiacas de tamaño conservado, sin desviación septal y relación VD/VI menor a 1. Árbol tráqueo-bronquial principal permeable. Grandes vasos mediastínicos de trayecto y calibre normal. Placas de ateroma calcificadas. Pulmones bien insuflados, con nódulos centrolobulillares de morfología de árbol en brote en el segmento basal lateral del LID y lóbulo medio. Menor volumen pulmonar y opacidades en vidrio esmerilado, asociadas a engrosamiento intersticial de la base izquierda compatible con linfangitis carcinomatosa. Multiples imágenes nodulares densas, espiculadas bilaterales, de predominio basal, de hasta 12 mm. No se observa derrame pleural ni neumotórax. No se identifica linfonodos mediastínicos aumentados de tamaño. Nódulos tiroideos hipodensos bilaterales de hasta 8 mm. Lesiones osteoblásticas de hasta 11 mm en cuerpos y elementos posteriores de vértebras dorsales y esternón.

Impresión:
Examen sin evidencias de tromboembolismo pulmonar actual. Signos de diseminación neoplásica intratorácica pulmonar y ósea. Hallazgos a nivel de segmentos basal lateral del LID y lóbulo medio de probable origen infeccioso Ateromatosis calcica de la aorta torácica. Nódulos tiroideos bilaterales, que se sugiere caracterizar con ultrasonido.